Informe de TC de tórax

Descripción de hallazgos:
Árbol tráqueo-bronquial principal permeable, con escasas mucosidades en traquea inferior. Engrosamiento bronquial bilateral. Calcificaciones parietales de aorta y troncos supraaórticos. Imágenes hipodensas centrales en el lumen de la arteria pulmonar interlobal, a nivel de su bifurcación y en rama para el segmento anterior del lóbulo superior izquierdo, con dilatación del vaso y extensión a ramas segmentarias y subsegmentarias en LM y lóbulo inferior derecho. También hay un defecto de llene similar en rama subsegmentaria basal posterior izquierda. Arteria pulmonar a nivel de la bifurcación de calibre normal. Cámaras cardiacas de tamaño normal, sin desviación de septo y con relación VD/VI menor a 1. Calcificaciones coronarias. Aumento de grosor de las paredes del ventrículo izquierdo. Condensaciones periféricas en segmento superior y basal posterior del LID y en segmento anterior del LSD, heterogéneas. Pequeña opacidad periférica de relleno alveolar periférica lingular inferior. Derrame pleural derecho moderado. Opacidad nodular de baja densidad en segmento basal posterior del LII, que contacta pleura y diafragma, de aproximadamente 23mm. Algunos nódulos pulmonares sólidos bilaterales, de hasta 4mm. Enfisema centrolobulillar y paraseptal bilateral, de predominio lóbulos inferiores y mayor a derecha. Engrosamiento septal en LID. Linfonodos mediastínicos e hiliares menores de 10 mm, algunos con calcificaciones. No se observan lesiones óseas traumáticas ni destructivas en esqueleto toráxico. Nódulos hipodensos tiroideos bilaterales. Dilatación de vía biliar extrahepática hasta 10 mm. Pequeñas imágenes hipodensas hepáticas, posiblemente quistes.

Impresión diagnóstica:
Signos de tromboembolismo pulmonar agudo bilateral, sin signos de sobrecarga ventricular derecha. Focos de condensación y relleno alveolar periféricos bilaterales, que pueden corresponder a infartos - hemorragias pulmonares. Moderado derrame pleural derecho. Nódulos pulmonares bilaterales de naturaleza indeterminada. Enfisema pulmonar. Hipertrofia ventricular izquierda. Nódulos tiroideos. Ateromatosis aortocoronaria y de troncos supraaórticos.